DESCRIPCIÓN DE HALLAZGOS:
Cánula de traqueostomía bien posicionada. Han reaparecido numerosos focos de relleno alveolar, vidrio esmerilado y condensación multifocales bilaterales, que predominan en el campo pulmonar derecho. También persisten algunos de los focos nodulares periféricos que eran de mayor tamaño en estudio previo, p.ej. uno de 18 mm en el lóbulo superior derecho. Engrosamiento liso de los septos. Derrame pleural bilateral leve, que ha disminuido respecto a estudio previo. Persisten las atelectasias bilaterales, con atelectasia de ambos lóbulos inferiores, que ha aumentado en base pulmonar derecha. Corazón aumentado de tamaño, sin cambios significativos. Pericardio sin derrame. Dilatación de la arteria pulmonar, de hasta 40 mm. Adenopatías mediastínicas bilaterales, la mayor de hasta 18 mm paratraqueal inferior derecha. Sonda enteral con extremo distal en abdomen. Catéteres venosos centrales subclavio y yugular derecho, con extremo distal en vena cava superior. Resto del estudio sin nuevos hallazgos.

IMPRESIÓN:
Han reaparecido focos de condensación y relleno alveolar multifocal bilateral, de predominio derecho. Persisten algunos de los focos de condensación nodulares. Signos de congestión e hipertensión pulmonar Derrame pleural bilateral que ha disminuido levemente. Mayor compromiso atelectásico de lóbulos inferiores.